HALLAZGOS:
Vía aérea principal permeable. Los nódulos pulmonares conocidos persisten sin cambios. No ha aparecido nuevos nódulos sospechosos. No se observan imágenes de condensación. Persiste leve enfisema paraseptal con algunas opacidades reticulares adyacente, sin cambios significativos. No se observa derrame pleural ni pericárdico. No se observan adenopatías mediastínicas ni hiliares. Grandes vasos mediastínicos de trayecto y calibre normal. Esqueleto torácico sin lesiones destructivas evidentes.

IMPRESIÓN:
Nódulos pulmonares, sin cambios respecto estudio previo. Leve enfisema, estable respecto de estudio previos.